Hallazgos: Examen técnicamente adecuado, con buena opacificación de la arteria pulmonar y sus ramas. El examen muestra un defecto de llene compatible con trombo agudo en la rama para el lóbulo inferior izquierdo, con extensión hacia segmentos basales, con menor compromiso del segmento anterior. Tronco de la arteria pulmonar de 24 mm de diámetro. Cámaras cardiacas de tamaño conservado, con relación VD/VI > 1. Grandes vasos mediastínicos de trayecto y calibre conservados. Ateromatosis calcificada aórtica y coronaria. No se observan linfonodos mediastínicos aumentados de tamaño. Superficies pleurales y pericardio sin alteraciones. Tráquea y bronquios principales permeables. Leve engrosamiento bronquial Pulmones adecuadamente insuflados, sin imágenes de condensación ni nódulos. Cambios de aspecto cicatricial asociadas a bronquiectasias por tracción en segmento apical derecho. Esqueleto torácico sin lesiones destructivas o infiltrativas evidentes. Dilatación de asas intestinales visibles.
Impresión: Tromboembolismo pulmonar de aspecto reciente, con signos de sobrecarga derecha.